Tomografía computada de tórax
Antecedentes: Sepsis sin foco.
Hallazgos: Vía aérea permeable. Corazón de configuración normal. No se observa derrame pericárdico. No hay adenopatías hiliares ni mediastínicas. Pulmones de volumen y arquitectura conservada. No se observa foco de condensación, masas ni nódulos sólidos no calcificados de carácter sospechoso. No hay derrame pleural ni neumotórax. Deformación con hundimiento del arco anterior de la sexta costilla izquierda con una lesión mixta en su espesor que demuestra algunas áreas de disrupción de la cortical.
Impresión: Lesión ósea mixta en el arco anterior de la sexta costilla izquierda con signos de fractura. Hueso patológico?. Estudiar en forma dirigida.